TC DE TÓRAX

DESCRIPCIÓN DE HALLAZGOS:
Examen técnicamente adecuado, con buena opacificación de la arteria pulmonar y sus ramas. Defecto de llene compatible con trombo agudo para los segmentos basales del lóbulo inferior derecho y segmentos apical y posterior del lóbulo superior derecho, sin imágenes de infarto pulmonar. Tronco de la arteria pulmonar de 28 mm de diámetro. Cámaras cardiacas de tamaño conservado, con relación VD/VI < 1. Grandes vasos mediastínicos de calibre y trayecto normales. No se observan linfonodos mediastínicos aumentados de tamaño. Superficies pleurales y pericardio sin alteraciones. Árbol traqueo-bronquial principal permeable. No se observan imágenes de condensación ni nódulos de carácter sospechoso. Esqueleto torácico sin lesiones traumáticas actuales ni infiltrativas evidentes. Fracturas antiguas costales bilaterales, con signos de consolidación.

IMPRESIÓN DIAGNÓSTICA:
Hallazgos compatibles con tromboembolismo pulmonar reciente, sin imágenes sugerentes de infarto pulmonar ni sobrecarga ventricular derecha.